TC de tórax

Descripción de hallazgos:
Adecuada opacificación de la arteria pulmonar y de sus ramas principales. No se identifican defectos de llene compatibles con trombos. Tronco la arteria pulmonar de calibre normal. Corazón de tamaño normal. Pericardio fino, con mínima cantidad de líquido. No se han agregado focos de condensación. Moderado derrame pleural derecho y leve izquierdo, ambos de densidad líquida. Se asocian atelectasias en ambos lóbulos inferiores y lóbulo medio. En el segmento lateral del lóbulo inferior derecho se observa la masa pulmonar periférica ya conocida de 45 mm de diámetro mayor, que muestra incurvación de las estructuras broncovasculares que la marginan. Una segunda lesión parenquimatosa de 32 mm y de similares características se observa en el segmento medial del lóbulo medio. Grandes vasos mediastínicos de trayecto y calibre normales. No se observa adenopatías mediastínicas. Esqueleto torácico sin lesiones destructivas evidentes. Várices esofágicas prominentes.

Impresión:
Examen sin evidencia de tromboembolismo pulmonar. Hallazgos compatibles con atelectasia redonda del LID y LM. Moderado derrame pleural derecho y leve izquierdo. Resto sin cambios.